Tomografía computada de tórax
Descripción de hallazgos: Examen con artefacto de movimiento, lo que disminuye la sensibilidad del estudio. Adecuada opacificación de la arteria pulmonar y sus ramas. No se observan defectos de llene en el árbol arterial pulmonar compatibles con trombos. Tronco de la arteria pulmonar de 26 mm de diámetro. Corazón aumentado de tamaño en forma global, con relación VD/VI < 1. Placas de ateroma calcificadas en aorta torácica y vasos supra aórticos, algunas de estas placas de contornos algo irregulares. Adenopatías mediastínicas, la de mayor tamaño es de 25 mm, de ubicación paratraqueal baja a derecha. Pericardio sin alteraciones. Placas pleurales, algunas de ellas calcificadas, de distribución bilateral. Imagen nodular basal izquierda de 10 mm, la cual es rodeada por vasos pulmonares, que impresiona extrapulmonar, pudiese corresponder a un engrosamiento pleural o linfonodo intrapulmonar. Árbol traqueo-bronquial principal permeable, con engrosamiento de las paredes para los bronquios principales, lobares y segmentarios, de predominio a derecha, donde también son visibles escasas bronquiectasias de tipo cilindrico y tapones mucosos en los segmentos basales del LID. Imagen aérea bien definidas de 8 mm de longitud, hacia el aspecto postero-lateral derecho de la tráquea, previa bifurcación, que puede corresponder a un divertículo traqueal. Pulmones hipoinsuflados. Enfisema paraseptal apical derecho, identificándose además una bula de 23 mm en este nivel. También en visible en esta región imágenes en vidrio esmerilado con algunas bronquiolectasias por tracción de aspecto residual. Atelectasias subsegmentarias bibasales y banda atelectasica gruesa basal derecha. Acuñamiento anterior del cuerpo vertebral L1, de aspecto no reciente.
Impresión: Examen sin evidencias de tromboembolismo pulmonar. Enfisema pulmonar. Signos de enfermedad de la vía aérea, con engrosamiento de las paredes bronquiales y escasas bronquiectasias basales derechas. Cardiomegalia. Adenopatías mediastínicas. Placas pleurales calcificadas, que pueden estar en contexto de enfermedad pleural relacionada al asbesto. Ateromatosis aortica y de vasos supraaórticos. Acuñamiento anterior del cuerpo vertebral L1, de aspecto no reciente.